Tomografía computada de tórax

Hallazgos:
Adecuada opacificación de la arteria pulmonar y sus ramas. Defectos de llene en ramas para el segmento apical y posterior del LSD y en la bifurcación de la arteria para el LM, compatibles con trombos de aspecto subagudo. Tronco de la arteria pulmonar de 31 mm de diámetro, levemente aumentado. Cámaras cardiacas de tamaño conservado, con relación VD/VI < 1. Aorta de calibre normal. Masa de aspecto neoplasico en el segmento basal posterior del del LID, de aproximadamente 40 x 36 x 49 mm en sus diámetros principales, con algunas calcificaciones en su espesor, que oblitera bronquios subsegmentarios y contacta la pleural a la altura de la 10ª costilla en su aspecto posterior, sin compromiso óseo evidente. Imagen nodular de 17 mm en el borde mediastínico del segmento basal posterior del LID, posiblemente del mismo origen. Adenopatías paratraqueales superiores e inferiores, prevasculares, subaorticas, subcarinales, e hiliares bilaterales de hasta 24 mm. Adenopatías retrocrurales de hasta 11 mm. Árbol traqueo-bronquial principal permeable. Foco de condensación periférico en el segmento basal lateral del LID. Engrosamiento de septos interlobulillares en la base derecha. Nódulo sólido de 7 mm en el segmento basal lateral del LID (imagen 195). Atelectasias subsegmentarias bibasales. Superficies pleurales y pericardio sin alteraciones. Tiroides aumentada de tamaño. Esqueleto torácico sin lesiones traumáticas ni infiltrativas evidentes.

Impresión:
Compatible con tromboembolismo pulmonar en ramas segmentarias para el LSD y LM, de aspecto subagudo, sin signos de sobrecarga ventricular. Masa de aspecto neoplasico en el LID, con adenopatías mediastínicas, hiliares y retrocrurales, y signos de linfangitis carcinomatosa. Imagen nodular en el borde mediastínico del segmento basal posterior del LID, posiblemente del mismo origen. Nódulo pulmonar del LID, inespecífico. Foco de condensación en el segmento basal lateral del LID. Bocio difuso.